TOMOGRAFÍA COMPUTADA DE TÓRAX
Antecedentes clínicos de Ca recto en control. Se dispone de tomografía computada previa del 03/01/1007 para comparar. Hallazgos. Tráquea y bronquios de calibre normal, permeable. No se han agregado lesiones nodulares pulmonares ni áreas de condensación. No se ha agregado derrame pleural. Corazón de tamaño y configuración normales. Arteria pulmonar de calibre conservado. Aorta de calibre y trayecto normal. Vena cava superior permeable. Tronco vasculares supraaórticos sin alteraciones. No se han agregado adenopatías mediastínicas ni axilares. Pared torácica sin alteraciones. No se han agregado lesiones óseas destructivas. Persisten leves cambios degenerativos de la columna dorsal.
IMPRESIÓN DIAGNÓSTICA: Control neoplasia de recto. Examen sin evidencias de diseminación al tórax. No hay variaciones significativas respecto del control previo.